INFORME DE TC DE TÓRAX

DESCRIPCIÓN DE HALLAZGOS:
Tráquea y bronquios permeables, de calibre conservado. Discreta enfisema paraseptal apical bilateral. No se observa focos de condensación ni nódulos mayores de 3 mm. No se observa derrame pleural. Grandes vasos de trayecto y calibre conservado. Corazón de tamaño normal. Pericardio sin alteraciones. Linfonodos hiliares y mediastínicos normales. Quistes hepáticos de hasta 6.5 cm. de diámetro.

IMPRESIÓN DIAGNÓSTICA:
Discreto enfisema pulmonar. Quistes hepáticos.